Hallazgos: Examen técnicamente adecuado, con buena opacificación de la arteria pulmonar y sus ramas. Defectos de llene hipodensos centrales, en ambas arterías principales previo a la bifurcación, con extensión a ramas lobares y segmentarias bilaterales. Tronco de la arteria pulmonar de 23 mm de diámetro. Corazón levemente aumentado de tamaño, a expensas de las cámaras cardíacas derechas, con relación VD/VI > 1. Calcificaciones en arteria coronarias. Grandes vasos mediastínicos de calibre y trayecto habituales Tenues calcificaciones parietales en arco aórtico. No se observan linfonodos mediastínicos aumentados de tamaño. Superficies pleurales y pericardio sin alteraciones. Árbol traqueo-bronquial principal permeable. Pulmones adecuadamente insuflados, sin imágenes de condensación ni nódulos pulmonares mayores de 6 mm. Esqueleto torácico sin lesiones infiltrativas evidentes. Hernia hiatal de hasta 50 mm de diámetro.
Impresión diagnóstica: Extenso tromboembolismo pulmonar central, con signos de sobrecarga del VD. Ateromatosis aortocoronaria.